DESCRIPCIÓN DE HALLAZGOS: Examen técnicamente adecuado, con buena opacificación de la arteria pulmonar y sus ramas. No se observan defectos de llene en el árbol arterial pulmonar compatibles con trombos. Tronco de la arteria pulmonar de 26 mm de diámetro. Cámaras cardiacas aumentadas de tamaño, con relación VD/VI < 1. Grandes vasos mediastínicos de calibre y trayecto conservados. Ateromatosis aórtica y de vasos supraaórticos. Stent coronario. Linfonodos mediastínicos levemente aumentados de tamaño. Moderado derrame pleural bilateral simétrico, que determina atelectasias pasivas en ambos lóbulos inferiores. Superficie pericárdica sin alteraciones. Árbol traqueo-bronquial principal permeable. Pulmones sin imágenes de condensación ni nódulos sospechosos. Enfisema centroacinar y paraseptal, de predominio en lóbulos superiores y que en los ápices se agrupa formando bulas. Atenuación en vidrio esmerilado tenue, de distribución peribroncovascular y predominio apical. Esqueleto torácico sin lesiones agresivas.
IMPRESIÓN DIAGNÓSTICA: Examen sin evidencias de tromboembolismo pulmonar. Moderado derrame pleural bilateral. Cardiomegalia. Enfisema pulmonar con áreas de atenuación en vidrio esmerilado, hallazgos que pueden estar en relación el habito tabáquico. Ateromatosis aórtica y de vasos supraaórticos.